TC de tórax

Descripción de hallazgos:
Se obtuvo una adecuada representación tanto de la aorta torácica como de la arteria pulmonar. Aorta torácica de calibre normal, sin evidencia de hematoma mural ni disección. La aorta ascendente mide 35 mm, y el segmento descendente 25 mm. Ateroma caracterizado por placas parcialmente calcificadas en el arco y troncos supra aórticos, provocando estenosis leve en el origen de la subclavia izquierda. Como variante hay origen conjunto del tronco braquiocefálico y la carótida común izquierda. Corazón de tamaño normal. Tronco y ramas de arteria pulmonar permeables, sin evidencia de tromboembolismo. Nódulo pulmonar calcificado en lóbulo inferior derecho asociado a ganglios calcificados en ese hilio pulmonar y mediastino subcarinal. Tráquea y bronquios principales permeables. Pulmones insuflados, sin foco de condensación. No se demostró derrame pleural ni neumotórax, tampoco derrame pericárdico.

Impresión:
Examen negativo para tromboembolismo pulmonar y síndrome aórtico agudo. Ateroma aortocoronario. Granuloma calcificado en lóbulo inferior derecho y mediastino.